Descripción de hallazgos:
Tráquea y bronquios permeables. No se observan imágenes de condensación. Han aparecido un nódulo sólido en el segmento apical del lóbulo superior derecho de 7 mm de diámetro (imagen 99) y un pequeño nódulo adyacente a la cisura mayor derecha de 3 mm de diámetro (I: 189). El resto de las pequeñas imágenes nodulares (todas menores de 4 mm) en el pulmón derecho descritas en los estudios previos, no muestran cambios. Superficies pleurales y pericardio sin alteraciones. Grandes vasos mediastínicos de calibre y trayecto normales. No se observa adenopatías mediastínicas. No se observa lesiones óseas traumáticas ni destructivas. Reservorio de quimioterapia en región pectoral derecha con catéter venoso con extremo distal en aurícula derecha.

Impresión:
Nódulos sólidos en el LSD y cisural derecho de naturaleza indeterminada, no presentes en los estudios previos. El resto de los nódulos pulmonares derechos no presentan variaciones.